TC de tórax

Hallazgos:
Aorta torácica de calibre y trayecto normal en todos sus segmentos. Las medidas de la raíz aórtica son las siguientes: el anillo valvular aórtico mide 24 x 17 mm, la porción sinusal 29 x 27 x 31 mm, la unión sino-tubular 27 x 25 mm y la aorta ascendente mide 26 x 29 mm. El tronco de la arteria pulmonar mide 22 mm. Origen convencional de los troncos supraaórticos, que no muestran alteraciones en sus segmentos evaluados. No se observa defectos de llene compatibles con trombos, hematomas parietales o disección aórtica. Tampoco se observa placas ateromatosas en la pared aórtica. Corazón de tamaño normal, con relación VD/VI < 1. Pericardio sin alteraciones. Calcificaciones de arterias coronarias. Tráquea y bronquios principales permeables. Pulmones bien insuflados, sin imágenes de condensación ni nódulos sospechosos. Fina cisura accesoria en el lóbulo superior derecho. Quiste aéreo de 19 mm en el lóbulo inferior izquierdo. No se observa derrame pleural. No se observa linfonodos mediastínicos mayores de 10 mm. No se observa lesiones óseas traumáticas ni destructivas.

Impresión:
Ateromatosis calcificada de arterias coronarias.